INFORME DE TC DE TÓRAX

HALLAZGOS:
En el presente examen no se observa hematoma intramural de la aorta ascendente descrita en examen previo. En la aorta descendente proximal, a la altura del tronco de la AP, se observa flap de disección que se extiende por 36mm, en la misma zona de la ulcera descrita en examen previo. Desde la aorta descendente proximal se observa un flap de disección que llega hasta las arterias ilíacas, de similares características a control previo. Los troncos supraaórticos se observan permeables y de calibre conservado. La arteria mesentérica superior y tronco celíaco nacen del lumen verdadero. La arteria renal izquierda nace del lumen verdadero y la derecha del lumen falso La aorta ascendente mide 31 mm y la aorta descendente 30 mm. Corazón de tamaño normal. No se observa derrame pericárdico. No se observan defectos de llene en la arteria pulmonar ni sus ramas. No se observa derrame pleural. Bandas atelectásicas en ambos lóbulos inferiores. No se observan nódulos pulmonares sospechosos. Glándula tiroides aumentada de tamaño y con algunas imágenes nodulares en su espesor.

IMPRESIÓN DIAGNÓSTICA:
Disección de aorta descendente proximal en el sitio de la ulcera del control previo. Disección de la aorta descendente que se extiende hasta las arterias iliacas, de similares características a control previo.